INFORME DE TC DE TÓRAX

HALLAZGOS:
Árbol tráqueo-bronquial principal permeable. Enfisema paraseptal leve de ambos lóbulos superiores. Foco en vidrio esmerilado, peribroncovascular, en el segmento anterior del LSI, de aspecto inflamatorio. Pequeños nódulos sólidos en el segmento anterior del LSD, el mayor de ellos mide 4 mm. Derrame pleural bilateral de moderada cuantía, asociado a atelectasias adyacentes. Linfonodo hiliar derecho de hasta 14 mm. Linfonodos aumentados de tamaño supraclaviculares y cervicales inferiores a izquierda, de hasta 12 mm. Corazón de tamaño normal. Grandes vasos mediastínicos de trayecto y calibre normal. Catéter venoso central derecho con extremo en vena cava superior. Sonda enteral avanzada a abdomen. Esqueleto óseo sin lesiones destructivas.

IMPRESIÓN:
Adenopatías cervicales inferiores y supraclavicular izquierdas, e hiliar derecha, que probablemente corresponden a diseminación. Pequeños nódulos pulmonares de aspecto indeterminado. Foco en vidrio esmerilado en el LSI, de aspecto inflamatorio. Leve enfisema. Derrame pleural bilateral, moderado.